Informe de TC de tórax

Hallazgos:
Árbol tráqueo-bronquial principal permeable. Bronquiectasias cilíndricas y quísticas de predominio central en lóbulo medio, segmento superior del LID, segmentos basales posteriores bilaterales y língula. Nódulos centrolobulillares con distribución en árbol en brote bilaterales, mayores en lóbulo inferior izquierdo, confluentes en língula y lóbulos inferiores. Foco de condensación en el segmento basal posterior del lóbulo inferior izquierdo y pequeño foco de relleno alveolar basal posterior en LID. Tenues opacidades en vidrio esmerilado en lóbulo inferior izquierdo. No se observa derrame pleural. No se observan linfonodos mediastínicos mayores de 10 mm. Corazón de tamaño normal. Grandes vasos mediastínicos de trayecto y calibre normales.

Impresión:
Bronquiectasias bilaterales y signos de bronquiolitis infecciosa. Foco de condensación en lóbulo inferior izquierdo.